TC de tórax

Hallazgos:
Árbol traqueo-bronquial principal permeable. Desviación de la tráquea a derecha en su segmento superior. No se observan nódulos sospechosos. En el segmento inferior de la língula, se observa una banda atelectásica subsegmentaria, asociada a engrosamiento septal y bronquiectasias, sin cambios. Escaso enfisema centrolobulillar bilateral, sin cambios. Superficies pleurales y pericardio sin alteraciones. Dilatación de la raíz aórtica, mide 42 mm y leve ateromatosis de la aorta descendente. El tronco de la arteria pulmonar es de calibre normal, mide 29 mm. Cambios postquirúrgicos de esofagectomía con ascenso gástrico retroesternal. No se observa linfonodos mediastínicos aumentados de tamaño. Corazón aumentado, con aumento de tamaño de la aurícula derecha. Esqueleto torácico sin lesiones traumáticas ni destructivas. Aumento de la cifosis dorsal.

Impresión:
Examen sin evidencias de diseminación intratorácica. Leve enfisema pulmonar. Cardiomegalia con aumento de tamaño de la aurícula derecha. Dilatación de la raíz aórtica y leve ateromatosis de la aorta descendente.